Hallazgos: Tubo endotraqueal con su extremo distal a 1,6 cm de la carina. Árbol tráqueo bronquial principal permeable. Línea venosa en vena cava superior. Extenso derrame pleural bilateral. Condensación del sector posterior de ambos campos pulmonares, posiblemente por atelectasia pasiva secundaria al derrame pleural. Calcificaciones en el plano de la válvula aórtica. Calcificaciones parietales en el arco aórtico. Calcificaciones en arterias coronarias. Cámaras cardiacas de tamaño normal.